Descripción de hallazgos:
Examen técnicamente adecuado, con buena opacificación de la arteria pulmonar y sus ramas. Defectos de llene centrales de las ramas arteriales pulmonares para los segmentos basales derechos e izquierdos, de aspecto agudo. Tronco de la arteria pulmonar de calibre normal, mide 23 mm de diámetro. Cámaras cardiacas de tamaño conservado, con relación VD/VI < 1. Grandes vasos mediastínicos sin alteraciones. No se observa linfonodos mediastínicos aumentados de tamaño. Superficies pleurales y pericardio sin alteraciones. Árbol traqueo-bronquial principal permeable. Condensaciones en los segmentos basales posteriores izquierdos, sugerentes de infartos pulmonares. No hay imágenes de condensación del parénquima pulmonar derecho. No se identifica nódulos pulmonares mayores de 5 mm. Esqueleto torácico sin lesiones destructivas ni infiltrativas evidentes.

Impresión diagnóstica:
Tromboembolismo pulmonar bilateral de las ramas segmentarias basales posteriores de ambos lóbulos inferiores, de aspecto agudo y sin signos de sobrecarga ventricular. Imágenes de condensación basales posteriores izquierdas sugerentes de infartos pulmonares.